HALLAZGOS: Pequeño nódulo de 2 mm. de diámetro en el segmento lateral del lóbulo medio, sin cambios con respecto a tomografía previa. Pequeños calcificados no mayores de 2 mm. de diámetro en el segmento basal lateral del lóbulo inferior izquierdo y segmento superior de este lóbulo, de aspecto benigno. Tampoco presentan cambios con respecto a tomografía previa. El árbol tráqueo bronquial principal se observa permeable. Las estructuras vasculares mediastínicas no presentan alteraciones. No observo derrame pleural. No observo derrame pericárdico. Catéter de quimioterapia en vena cava superior.